Tomografía computada de tórax
Descripción de hallazgos: Tráquea y bronquios principales permeables No se observan focos de condensación ni nódulos pulmonares. No se identifica derrame pleural ni pericárdico. Corazón de tamaño normal. Grandes vasos mediastínicos permeables y de calibre conservado. No se identifican linfonodos aumentados de tamaño. Alteración de la morfología del cuarto arco costal anterior derecho, sin cambios. Tejido tímico en mediastino anterior, con aspecto de hiperplasia.
Impresión: Sin signos de diseminación torácica.